TC de tórax
Hallazgos: Vía aérea principal permeable. No se observa focos de condensación ni nódulos de carácter sospechoso. Leve enfisema pulmonar paraseptal. Densidades en banda subpleurales gruesas en el segmento basal anterior del lóbulo inferior derecho, en el segmento anterior de lóbulo superior derecho y en el lóbulo medio, que determinan leve incurvación de las estructuras broncovasculares y una pequeña atelectasia de morfología redonda. En menor medida se observan estos mismos hallazgos en la língula y segmento basal anteromedial del lóbulo inferior izquierdo. No se observa derrame pleural ni nódulos pleurales. Aumento difuso de tamaño de la glándula tiroides. Grandes vasos mediastínicos permeables y de calibre conservado. Placas de ateroma parietales aórticas y de origen de los troncos supraaórticos. Corazón de tamaño normal. Densas calcificaciones en la válvula aórtica y en el anillo mitral. Leve aumento de grosor de la pared del ventrículo izquierdo. No se observa derrame pericárdico. Calcificaciones coronarias. No se observa linfonodos mediastínicos mayores de 10 mm, algunos están calcificados subcarinales y en el hilio izquierdo. Sin lesiones óseas de carácter agresivo.
Impresión: Los hallazgos descritos en las bases pulmonares son compatibles con enfermedad pulmonar relacionada a asbesto (asbestosis). Ateromatosis aortocoronaria. Bocio difuso.